TOMOGRAFÍA COMPUTADA DE TÓRAX
HALLAZGOS: Tubo traqueal con extremo distal a 50 mm de la carina. Tráquea y bronquios principales permeables. Se mantienen de similar extensión y número los focos de condensación bilaterales. Ha aumentado el derrame pleural bilateral, particularmente a izquierda, con mayor compromiso atelectásico de ambos lóbulos inferiores. Mínimo derrame pericárdico. Corazón de tamaño normal. Calcificaciones coronarias. Grandes vasos mediastínicos de calibre y trayecto normales. Ateromatosis cálcica aórtica y de vasos supra aórticos. Catéter venoso central yugular interno derecho y subclavio derecho con extremo distal en vena cava superior. Sonda enteral con extremo distal en antro gástrico. Linfonodos mediastínicos de tamaño normal. Várices periesofágicas sin cambios. No se observan lesiones óseas traumáticas ni destructivas en el esqueleto torácico.
IMPRESIÓN: Focos de condensación bilaterales similares a examen previo, compatibles con neumonia multifocal, con aumento del componente atelectásico en ambos lóbulos inferiores. Aumento del derrame pleural bilateral, mayor en la izquierdo. Resto sin cambios significativos.